TC de tórax
Hallazgos: Árbol traqueo bronquial principal permeable. Atelectasias pasivas en el lóbulo inferior izquierdo. Derrame pleural izquierdo de leve a moderada cuantía, derrame pleural derecho leve. No se visualiza masas pulmonares. Aorta y arteria pulmonar de calibre normal. Calcificaciones en la aorta torácica y las arterias coronarias. Corazón de tamaño normal. No observo derrame pericárdico. Engrosamiento difuso de las paredes del esófago torácico. Imágenes correspondientes a estructuras vasculares serpiginosas en torno al esófago distal, correspondiente a várices esofágicas.
Impresión: Derrame pleural bilateral mayor a izquierda. Várices esofágicas. Engrosamiento difuso del esófago, más probablemente de origen inflamatorio.